Informe de TC de tórax
Hallazgos: Árbol traqueo bronquial principal permeable. Opacidades centro lobulillares ramificadas en segmento ápico posterior del lóbulo superior izquierdo y segmento superior del lóbulo inferior de este mismo campo pulmonar. Estas imágenes no estaban presentes en estudio previo. No observo foco de condensación propiamente tal. La aorta y la arteria pulmonar mantienen calibre normal, calcificaciones ateromatosas en el arco aórtico. Corazón de tamaño normal. No hay derrame ni engrosamiento pericárdico. Persisten las múltiples lesiones óseas mixtas predominantemente líticas vertebrales costales en el esternón y las escápulas. No observo derrames pleural ni pericárdico. Hay una adenopatía aorto pulmonar, de 11 mm, ya presente en estudio previo y sin variaciones significativas.
Impresión: En el examen no se demuestra foco neumónico. Las opacidades descritas en lóbulo superior izquierdo e inferior izquierdo son sugerentes de foco de bronquiolitis infecciosa. Extenso compromiso óseo en el contexto de su enfermedad de base.